TC de tórax

Descripción de hallazgos:
Tráquea y bronquios permeables, de calibre normal. Parénquima pulmonar sin focos de condensación. Banda ateletásica subsegmentarias basales escasas. En el territorio vascular pulmonar no se observan defectos de llene que sugieran tromboembolismo. El tronco de la arteria pulmonar es de calibre normal. Corazón de tamaño normal. La relación ventrículo derecho - ventrículo izquierdo es menor de 1. Pericardio sin alteraciones. Aorta torácica de trayecto y calibre conservado. Arteriosclerosis aórtica y coronaria. Linfonodos mediastínicos e hiliares de tamaño normal. Hernia de Bochdalek derecha con contenido adiposo. No se observa derrame pleural. En la región cervical inferior izquierda, se observa una lesión nodular de 2.9 x 1.9 cm, en íntimo contacto con el lóbulo tiroideo izquierdo, que puede corresponder a una adenopatía o una lesión dependiente de la glándula tiroides. No se observan lesiones óseas destructivas.

Impresión:
Examen sin hallazgos sugerentes de tromboembolismo pulmonar o sobrecarga derecha. Escasas bandas atelectásicas bibasales. Arteriosclerosis aórtica y coronaria. Nódulo sólido cervical inferior izquierdo que con mayor probabilidad corresponde a una adenopatía.